Tomografía computada de tórax

Hallazgos:
Tráquea y bronquios principales permeables. Secreciones traqueales escasas. Leve engrosamiento bronquial algo mayor en lóbulo inferior derecho. No se identifican imágenes de condensación ni nódulos pulmonares sospechosos. Granulomas calcificados de hasta 3 mm Tenues opacidades lineales y escaso vidrio esmerilado, asociado a engrosamiento septal y de los bronquios del lóbulo inferior derecho. Atelectasias lineales bibasales y banda atelectásica en segmento basal anteromedial del lóbulo inferior izquierdo, con algunas bronquiectasias por tracción. Mínimo derrame pleural laminar derecho. Pequeña hernia de Bochdalek del aspecto posterior del hemidiafragma izquierdo, sin signos de complicación. No se observa derrame pericárdico. Corazón de tamaño conservado. Placas calcificadas en vasos coronarios y en el plano valvular aórtico. Grandes vasos mediastínicos de calibre y trayecto conservados. Placas calcificadas aórticas y en vasos supraaórticos. Como variante anatómica se observa arco aórtico bovino. Vía venosa yugular derecha, con extremo distal en vena cava superior. Fractura antigua del aspecto lateral de la quinta costilla izquierda. Fracturas de aspecto reciente de la 9ª y 10ª costillas izquierdas. Pequeña hernia hiatal por deslizamiento.

Impresión:
Escasas opacidades en vidrio esmerilado en lóbulo inferior derecho, asociado a engrosamiento bronquial, que pudieran ser de origen inflamatorio infeccioso incipiente o dado por hipoventilación. Mínimo derrame pleural derecho. Fracturas de aspecto reciente de los 9ª y 10º arcos costales izquierdos. Ateromatosis aortocoronaria y de vasos supraaórticos. Resto del estudio sin cambios significativos.